TC de tórax

Hallazgos:
Árbol traqueo-bronquial principal permeable. Disminución del engrosamiento bronquial. Ocupación por secreciones de tráquea y vía aérea periférica de los lóbulos inferiores. Han disminuido significativamente las opacidades pulmonares en vidrio esmerilado de los lóbulos superiores y lóbulo inferior izquierdo. Pequeñas opacidades peribronquiales en vidrio esmerilado en el lóbulo inferior izquierdo. Nódulo calcificado de 2 mm en segmento anterior de lóbulo superior izquierdo, benigno. Nódulo paracisural en el lóbulo superior izquierdo de 6 mm, sin cambios. Enfisema pulmonar de predominio paraseptal en segmentos apicales, mayor a derecha, sin variaciones. Disminución de atelectasias bibasales y del derrame pleural bilateral, actualmente laminar. Superficies pleurales y pericardio sin alteraciones. Corazón de tamaño normal. No se observa derrame pericárdico. Grandes vasos mediastínicos de trayecto y calibre normales. Ateromatosis cálcica aortica y coronaria. No se observa linfonodos mediastínicos mayores de 10 mm. Esqueleto torácico sin lesiones destructivas.

Impresión diagnóstica:
Resolución casi completa del vidrio esmerilado bilateral. Disminución del derrame pleural bilateral.